Informe de TC de tórax
Hallazgos: Arbol traqueobronquial principal permeable. Pulmones adecuadamente insuflados, sin imágenes de condensación. Se observan un nódulo sólido de 2 mm en el segmento posterior del LSD (imagen 65), y dos nódulos sólidos de 2 mm en la língula y en el segmento basal posterior del LII (imagen 122). Engrosamiento pleural apical derecho. Resto de superficie pleural y pericardio sin alteraciones. Grandes vasos mediastínicos de trayecto y calibre normal. No se observa linfonodos mediastínicos aumentados de tamaño.
Impresión diagnóstica: Nódulos sólidos pulmonares de aspecto inespecífico.